TC de tórax
Hallazgos: Árbol tráqueo bronquial principal permeable. Pulmones adecuadamente insuflados. En el lóbulo superior derecho se observa extensas opacidades en vidrio esmerilado distribución preferentemente peribronquial asociado reticulado y nódulos centrolobulillares. En el resto del parénquima se observan focos de aumento atenuación en vidrio esmerilado peribronquial, más destacado en los lóbulos inferiores. No se observan focos de condensación. No hay signos sugerentes de fibrosis pulmonar. Superficies pericardio sin alteraciones. Corazón de tamaño normal. Grandes vasos mediastínicos con elongación de la aorta descendente y algunas calcificaciones parietales marginales. Linfonodos en la ventana aorto pulmonar de hasta 10 mm. Esqueleto torácico sin lesiones traumáticas. Cambios degenerativos en columna dorsal.
Impresión diagnóstica: Las alteraciones visualizadas en el parénquima pulmonar, especialmente en el LSD, pueden corresponder a la evolución de una neumonía. Dada la distribución de compromiso y el antecedente de artritis reumatoide no se puede descartar que las opacidades visibles, al menos en parte, correspondan a neumonía organizada.